Tomografía computada de tórax

Descripción de hallazgos:
Árbol tráqueo-bronquial principal permeable. Grandes vasos mediastínicos de trayecto y calibre normal. Pulmones bien insuflados, sin imágenes de condensación Nódulo de 6 mm en segmento superior del lóbulo inferior izquierdo. Nódulo de 6 mm en segmento posterior del lóbulo inferior derecho. No se observa derrame pleural. No se observa linfonodos mediastínicos aumentados de tamaño. Corazón de tamaño normal. Hígado con múltiples lesiones hipovasculares de hasta 4 cm.

Impresión:
Nodulos pulmonares en lóbulo inferior izquierdo y derecho. Lesiones hipovasculares hepaticas